TOMOGRAFÍA COMPUTADA DE TÓRAX

HALLAZGOS:
Examen con adecuada opacificación de la arteria pulmonar y sus ramas, sin identificarse defectos de llene compatibles con trombos. Vía aérea principal permeable. Enfisema paraseptal leve y centroacinar moderado. Tenue patrón en mosaico pulmonar en los lóbulos inferiores. No se observan focos de condensación ni nódulos mayores de 5 mm. No se identifica derrame pleural ni pericárdico. Corazón de tamaño normal, con relación VD/VI menor a 1. Ateromatosis coronaria y valvular aórtica. Grandes vasos mediastínicos de calibre normal, permeables. Tronco de la arteria pulmonar de calibre normal, mide 22 mm; leve dilatación de la arteria pulmonar derecha de hasta 27 mm. Ateromatosis aórtica y de vasos supraaórticos. No se observan adenopatías. No se observan lesiones óseas de aspecto agresivo. Lesiones quísticas renales bilaterales de hasta 43 mm a izquierda. Divertículos colónicos.

IMPRESIÓN:
Examen sin evidencia tromboembolismo pulmonar. Moderado enfisema pulmonar. Ateromatosis aortocoronaria y de vasos supraaórticos. Quistes renales bilaterales. Divertículos colónicos.